Hallazgos:
Tráquea y bronquios principales permeables, de calibre normal. Parénquima pulmonar de estructura normal, no se observan focos de condensación. Se observan nódulos pulmonares sólidos de 9 mm, 8 mm y 5 mm, ubicados en segmento anterior y posterior del lóbulo inferior derecho y segmento anteromedial del lóbulo inferior izquierdo respectivamente, y varios nodulod de 3 a 4 mm en lobulo inferior izquierdo. No se observa derrame pleural. Grandes vasos de trayecto normal. La aorta ascendente mide 29 mm y la descendente mide 24 mm. Placas de ateroma en aorta. El tronco de la arteria pulmonar mide 26 mm. Linfonodos mediastínicos, hiliares y parietales normales.

Impresión:
Nodulos pulmonares en lóbulos inferiores bilaterales, de aspecto indeterminado. Ateromatosis aortica.